Descripción de hallazgos:
Aorta torácica de calibre y trayecto conservados en todos sus segmentos, con algunas placas ateroma calcificados Segmento Medida (mm) Anillo valvular aórtico 27 Porción sinusal 25 Unión sino-tubular 24 Aorta ascendente proximal 25 Aorta ascendente distal 24 Arco aórtico transverso 23 Arco aórtico distal 23 Istmo 23 Aorta descendente 23 Aorta infradiafragmática 20 Aorta a la altura del tronco celíaco 18 Aorta a la altura de la arteria mesentérica superior 15 Aorta a la altura de las arterias renales 15 Aorta infrarrenal 14 Tronco de la arteria pulmonar de 27 mm de diámetro. Corazón de tamaño normal. Linfonodos mediastínicos de tamaño normal. Superficies pleurales y pericardio sin alteraciones. Árbol traqueo-bronquial principal permeable. Pulmones adecuadamente insuflados, sin imágenes de condensación ni nódulos >4 mm Opacidades reticulares bibasales Esqueleto torácico sin lesiones.

Impresión diagnóstica:
Examen sin evidencias de síndrome aórtico agudo. Ateromatosis aortica.